TC de tórax

Antecedentes clínicos:
Ca de ovario etapa IV en quimioterapia paliativa. Control tratamiento. No se dispone de estudios previos.

Hallazgos:
Árbol traqueo-bronquial principal permeable. Atelectasia pasiva parcial de los lóbulos inferiores, con bronquios permeables. Engrosamiento pleural bilateral con realce nodular de las hojas pleurales, asociado a derrame pleural loculado y tabicado. No se observa nódulos pulmonares. Corazón de tamaño normal. Pericardio sin alteraciones. Arteria pulmonar mide 31 mm, el resto de los grandes vasos mediastínicos de calibre y trayecto normales. Defecto periférico, parcialmente oclusivo, en la rama para el lóbulo inferior derecho de arteria pulmonar compatible con tromboembolismo. No hay evidencias de sobrecarga del VD. No se observa linfonodos mediastínicos aumentados de tamaño. Esqueleto torácico sin lesiones infiltrativas ni traumáticas evidentes. Reservorio en región pectoral derecha con catéter con extremo distal en vena cava superior.

Impresión:
Derrame pleural organizado y compromiso pleural de aspecto neoplásico bilateral. Atelectasia de lóbulos inferiores. Signos de tromboembolismo pulmonar, de aspecto no reciente.